Hallazgos: Árbol traqueo bronquial principal permeable. Estructuras vasculares mediastínicas de trayecto y calibre normal. No se observan linfonodos mediastínicos amentados de tamaño. En ambos pulmones se observa numerosas opacidades nodulares de distintos tamaños que van en un rango de pocos milímetros hasta 1 cm aproximadamente, algunas de ellas de contornos bien definidos y otras rodeada por un fino halo en vidrio esmerilado. En mucho de estos nódulos es posible observar su distribución peribronquiolar. En ambos pulmones se observa también algunos septos engrosados. No se observa focos de condensación ni derrame pleural.
Impresión: Los hallazgos descritos son compatibles con neumonia por varicela.